TC DE TÓRAX
HALLAZGOS: Tráquea y bronquios principales permeables. Algunas secreciones traqueales que se resuelven post tos. Leve engrosamiento bronquial bilateral. No se observan focos de condensación pulmonar. Imágenes centrolobulillares bilaterales en vidrio esmerilado, mayores en ambos lóbulos superiores. Nódulo pulmonar en el segmento apical del lóbulo superior izquierdo, 4 mm. (Imagen 37). Leve enfisema centrolobulillar, de predominio superior. Superficie pleural y pericárdica sin alteraciones. Grandes vasos mediastínicos de trayecto calibre normales, con ateromatosis calcificada aórtica y vasos supraaórticos. Corazón de tamaño normal. Con calcificaciones coronarias. No se reconocen linfonodos mediastínicos ni hiliares aumentados de tamaño. No se observan lesiones óseas de aspecto agresivo ni traumáticas.
IMPRESIÓN DIAGNÓSTICA: Engrosamiento bronquial y signos sugerentes de bronquiolitis respiratoria, posiblemente en contexto de tabaquismo. Leve enfisema pulmonar. Nódulo pulmonar en lóbulo superior izquierdo, inespecífico. Ateromatosis aórtica y coronaria.